Descripción de hallazgos: Tráquea y bronquios principales permeables. Leve engrosamiento de las paredes bronquiales de probable origen inflamatorio-infeccioso Pulmones bien insuflados, sin imágenes de condensación ni nódulos mayores de 5 mm. Enfisema pulmonar centrolobulillar aislado. No se observa derrame pleural ni pericárdico. Corazón de tamaño normal. Grandes vasos mediastínicos de trayecto y calibre conservado. Arteria vertebral izquierda con origen en arco aórtico. Linfonodos mediastínicos de tamaño normal. Linfonodos hiliares izquierdos calcificados. Esqueleto torácico sin lesiones traumáticas ni expectoración.
Impresión: Examen sin hallazgos significativos.